TC de tórax

Descripción de hallazgos:
Tubo traqueal con extremo distal a 29 mm de la carina. Tráquea distal y bronquios principales permeables. Persiste patrón de relleno alveolar multifocal, de mayor densidad, pero con menor extensión respecto a estudio previo, con disminución de compromiso especialmente en lóbulos inferiores. Ha aumentado el derrame pleural derecho. Ha aparecido derrame pleural izquierdo de moderada cuantía. Corazón de tamaño normal. Calcificaciones coronarias. Pericardio sin alteraciones. Grandes vasos mediastínicos de calibre y trayecto normales, permeables. Ateromatosis cálcica aórtica y de vasos supra aórticos. No se observan linfonodos mediastínicos aumentados de tamaño. Sonda enteral avanzada hasta abdomen. Várices esofágicas. Esqueleto torácico sin lesiones traumáticas ni infiltrativas evidentes.

Impresión:
Patrón de relleno alveolar multifocal, con menor compromiso de lóbulos inferiores respecto a examen previo. Derrame pleural bilateral de mayor cuantía. Resto del examen sin cambios significativos.